Informe de TC de tórax

Descripción de hallazgos:
Árbol traqueo bronquial principal permeable. No se observa imágenes de condensación ni nódulos pulmonares mayores a 5 mm. Superficies pleural y pericárdica sin alteraciones. Sin evidencias de derrame pleural. Corazón de tamaño normal. Grandes vasos mediastínicos de calibre y trayecto normales. Placas ateromatosas calcificadas en el arco aórtico. No se observa linfonodos mediastínicos aumentados de tamaño. Esqueleto torácico sin lesiones infiltrativas evidentes. Cambios degenerativos dorsales multisegmentarios.

Impresión diagnóstica:
Examen sin hallazgos patológicos.